Descripción de hallazgos:
Adecuado contraste de arteria pulmonar y ramas principales. No se observa defectos de llene sugerentes de trombos. Tronco de la arteria pulmonar de calibre normal, mide 24 mm. Corazón de tamaño normal, con relación ventrículo derecho - ventrículo izquierdo menor de 1. Calcificaciones en arterias coronarias. Leve cantidad de líquido pericárdico. Aorta permeable y de calibre normal, con placas de ateroma parcialmente calcificadas, algunas de superficie irregular, especialmente en el arco. Calcificaciones en el plano valvular aórtico. Linfonodos prevasculares, subcarinales, hiliares bilaterales, periesofágicos y retrocrurales de hasta 9 mm. Vía aérea principal permeable. Leve engrosamiento de las paredes bronquiales. No se observa imágenes de condensación. Algunas áreas de enfisema centrolobulillar bilateral en los lóbulos inferiores. Opacidad nodular derecha de aspecto benigno. Pequeñas opacidades nodulares y en vidrio esmerilado en la periferia del lóbulo inferior izquierdo inespecíficas. No se observa derrame pleural ni neumotórax. Tiroides difusamente aumentada de tamaño, con extensión hacia el mediastino anterosuperior. Fractura antigua del 8° arco costal posterior derecho.

Impresión:
Examen sin evidencias de tromboembolismo pulmonar. Ateromatosis cálcica aórtica y de arterias coronarias. Linfonodos mediastínicos e hiliares bilaterales levemente aumentados de tamaño. Bocio difuso endotorácico.